Informe de TC de tórax

Hallazgos:
Árbol traqueo-bronquial principal permeable, con secreciones en el lumen de la tráquea y bronquios fuentes. Engrosamiento difuso de las paredes bronquiales. No se observa focos de condensación. No se observa nódulos pulmonares mayores de 4 mm. Gran hernia hiatal, por un defecto diafragmático de aproximadamente 5,3 cm, conteniendo tejido adiposo, la unión gastro-esofágica, el fondo y el cuerpo gástrico en el tórax, lo que determina atelectasia parcial del lóbulo inferior izquierdo y del segmento lingular inferior. Superficies pleurales y pericardio sin alteraciones. No se observa derrame pleural. Corazón de tamaño normal. Calcificaciones en arterias coronarias. Grandes vasos mediastínicos de calibre normales. Aorta elongada, con calcificaciones parietales. No se observa linfonodos mediastínicos mayores de 10 mm. Esqueleto torácico sin lesiones traumáticas ni infiltrativas evidentes. Glándula tiroides aumentada de tamaño, con nódulos hipodensos bilaterales. Nódulo hipodenso renal derecho de 19 mm, inespecífico. Pequeño foco de adelgazamiento cortical en el riñón izquierdo, de aspecto cicatricial. Divertículos colónicos, sin signos de complicación.

Impresión:
Hernia diafragmática, con las características descritas. Ateromatosis aortocoronaria. Bocio nodular.